INFORME DE TC DE TÓRAX

DESCRIPCIÓN DE HALLAZGOS:
Mínimo derrame pleural bilateral. La aorta torácica muestra una leve dilatación de la porción ascendente que llega a 3,4 cm, con arco y segmento descendente de calibre normal, sin alteraciones parietales. Oclusión por material endoluminal hipodenso de la arteria carótida común izquierda. El tronco arterial braquiocefálico y la subclavia izquierda se ven permeables, sin evidencias de disección. Vía venosa central yugular derecha, con extremo distal en aurícula derecha. Hay un tubo traqueal, que se encuentra con su extremo distal aproximadamente 4 cm de la carina. No se observa estenosis de la traquea en los bronquios centrales. Parénquima pulmonar presenta una atelectasia cicatricial con bronquiectasias cilíndricas en segmento ápico posterior del lóbulo superior izquierdo, focos de consolidación y abundantes opacidades en árbol en brote en ambos lóbulos inferiores, de predominio en segmentos posteriores, y ocupación por material hiperdenso, compatible con material de contraste en los bronquios subsegmentarios basales del lóbulo inferior derecho. No observo lesiones pulmonares cavitadas. El esófago torácico proximal presenta un Stent en su interior, que tiene su lumen parcialmente ocupado por líquido, conformando un nivel. Incremento difuso de la densidad del tejido adiposo subcutáneo y también mediastínico, sin observar colección. Arteria pulmonar de calibre normal y permeable. Corazón de tamaño normal.

IMPRESIÓN DIAGNÓSTICA:
Oclusión de la arteria carótida común izquierda, plantea una disección. Los hallazgos descritos a nivel del parénquima pulmonar son compatibles con una bronconeumonia en lóbulos inferiores, de predominio en segmentos basales. Material de contraste a nivel de bronquio subsegmentarios en el lóbulo inferior derecho. Edema generalizado. Mínimo derrame pleural izquierdo.